Informe de TC de tórax
Hallazgos: Artefacto por movimiento respiratorio, que disminuye la calidad de imagen. Vía aérea principal permeable. Moderado derrame pleural izquierdo, con densidad de agua, sin signos de loculación ni engrosamiento o realce de las hojas pleurales. Se asocia a atelectasia completa del lóbulo inferior izquierdo y de parte del lóbulo superior izquierdo. Leve derrame pleural derecho, con atelectasia parcial del lóbulo inferior ipsilateral. Imágenes de relleno alveolar nodulares peribroncovasculares en el lóbulo superior derecho. Grandes vasos mediastínicos permeables y de calibre normal. Corazón de tamaño normal. Calcificación en el plano valvular aórtico. No se observa derrame pericárdico. Linfonodos mediastínicos prevasculares izquierdos, subcarinales y paracardíacos derechos levemente aumentados de tamaño hasta 11 mm. No se observa lesiones óseas destructivas.
Impresión: Moderado derrame pleural izquierdo sin signos de complicación. Leve derrame pleural derecho. Atelectasia lobar inferior izquierda y atelectasia parcial de lóbulo superior izquierdo inferior derecho. Focos de relleno alveolar nodulares del lóbulo superior derecho, posiblemente origen inflamatorio - infeccioso. Adenopatías mediastínicas.